Informe de TC de tórax

Descripción de hallazgos:
Examen técnicamente adecuado, con buena opacificación de la arteria pulmonar y sus ramas. No se observan defectos de llene en el árbol arterial pulmonar compatibles con trombos. Tronco de la arteria pulmonar de 31 mm de diámetro. Corazón globalmente aumentado de tamaño a expensas de la aurícula y ventrículo izquierdos, con relación VD/VI < 1. Grandes vasos mediastínicos de calibre y trayecto normales. No se observan adenopatías mediastínicas. Leve derrame pleural derecho hacia el aspecto declive, sin signos de loculación. No se observa derrame pericárdico. Árbol traqueo-bronquial principal permeable. No se observan imágenes de condensación ni nódulos de carácter sospechoso. Pequeños nódulos pulmonares de hasta tres milímetros en el segmento lateral (imagen 141) y medial del lóbulo medio (imagen 174). Atelectasias subsegmentarias bibasales, con tenues opacidades en vidrio esmerilado y engrosamiento septal liso. Mínimo enfisema centrolobulillar en el lóbulo superior izquierdo. Esqueleto torácico sin lesiones traumáticas ni infiltrativas evidentes. Nódulos de Schmorl los segmentos lumbares altos.

Impresión:
Examen sin evidencias de tromboembolismo pulmonar. Leve derrame pleural derecho. Signos de edema pulmonar. Cardiomegalia. Mínimo enfisema pulmonar. Pequeños nódulos pulmonares de naturaleza indeterminada.